Tomografía computada de tórax

Hallazgos:
Examen técnicamente suficiente, con buena opacificación de la arteria pulmonar y sus ramas. No se observa defectos de llene sugerentes de trombos. Tronco de la arteria pulmonar mide 25 mm. Cámaras cardíacas de tamaño normal, con relación VD/VI < a 1. No se observa derrame pericárdico. Grandes vasos mediastínicos de trayecto y calibre normal. Tenue ateromatosis mixta del arco aórtico. Superficies pleurales sin alteraciones. Adenopatías hiliares de hasta 9 mm a derecha. Vía aérea central permeable. Opacidades parcheadas en vidrio esmerilado de distribución predominantemente periférica, algunas de morfología redondeada, que comprometen todos los segmentos pulmonares, asociado a pequeños focos de condensación en la periferia de los lóbulos inferiores. No se observa lesiones óseas de aspecto agresivo.

Impresión diagnóstica:
Sin evidencia de tromboembolismo pulmonar. Hallazgos pulmonares altamente sugerentes de neumonía por COVID-19. Adenopatías hiliares de aspecto reactivo. Mínima ateromatosis aórtica.